INFORME DE TC DE TÓRAX
HALLAZGOS: Tráquea y vía aérea central permeables. Leve engrosamiento de las paredes bronquiales, especialmente el lóbulo inferior izquierdo donde se asocia a imágenes de impactación mucosa bronquial. Corazón globalmente aumentado de tamaño, especialmente dilatación de la aurícula izquierda. Aorta torácica moderadamente calcificada, arteria pulmonar de calibre normal. Derrame pleural bilateral de moderada cuantía. Escasas opacidades peribronquiales en vidrio esmerilado en el lóbulo inferior derecho, de aspecto inflamatorio - infeccioso. Ganglios mediastínicos menores de 10 mm, abundantes en ubicación paratraqueal y supraaórtica. No observo neumotórax.
IMPRESIÓN: Opacidades de aspecto inflamatorio - infeccioso en lóbulo inferior derecho. Cambios inflamatorios de la vía aérea de predominio en lóbulo inferior izquierdo. Derrame pleural bilateral leve. Cardiomegalia. Adenopatías mediastínicas posiblemente reactivas.